INFORME DE TC DE TÓRAX

DESCRIPCIÓN DE HALLAZGOS:
Árbol tráqueo-bronquial principal permeable. Pulmones bien insuflados, sin sombras de condensación. Nódulos calcificados de 3 y 4 mm en el segmento posterior de lóbulo superior derecho y en el anterior del lóbulo superior izquierdo respectivamente. Nódulo en vidrio esmerilado, de bordes cóncavos, de 4 m en el segmento lateral del lóbulo medio. Quistes de pared fina de 13 y 8 mm en el segmento superior del lóbulo inferior izquierdo y el segmento posterior del superior derecho respectivamente. No se observa derrame pleural. No se observa linfonodos mediastínicos aumentados de tamaño. Puentes aortocoronarios. Dilatación del tronco de la arteria pulmonar que alcanza los 34 mm. Calcificaciones en el cayado aortico y arteria coronaria izquierda.. Gran crecimiento auricular izquierdo con calcificaciones parietales aisladas. Suturas metálicas de esternotomía media.

IMPRESIÓN:
Nódulos pulmonares calcificados bilaterales de aspecto benigno. Nódulos pulmonar derecho de naturaleza indeterminada. Quistes pulmonares bilaterales aislados. Signos de hipertensión pulmonar. Gran crecimiento auricular izquierdo.